Tomografía computada de tórax
Descripción de hallazgos: Tres pequeños divertículos traqueales en situación posterolateral derecha de hasta 3,5 mm. Tráquea y bronquios principales permeables. Grandes vasos mediastínicos de trayecto y calibre normal. Calcificaciones parietales marginales en aorta y de menor grado en arterias coronarias. No se observa condensación ni nódulos de aspecto sospechoso. Finas bandas atelectasicas en língula. No se observa derrame pleural. No se observa linfonodos mediastínicos aumentados de tamaño. Corazón de tamaño normal. No se observa derrame pericárdico. Esqueleto torácico sin lesiones traumáticas ni destructivas.
Impresión: Examen sin evidencia de compromiso torácico secundario.